INFORME DE TC DE TÓRAX
HALLAZGOS: Vía aérea central permeable. Pequeñas secreciones traqueales. Engrosamiento difuso de los bronquios. Leve enfisema pulmonar centroacinar no confluente y mínimo paraseptal. Pequeños focos de opacidad en vidrio esmerilado peribronquiales en el segmento superior del lóbulo inferior derecho. Nódulo pulmonar sólido de 5 mm en el segmento lateral del lóbulo medio (imagen 214). Corazón de tamaño normal. Superficies pleurales y pericardio sin alteraciones. Grandes vasos mediastínicos de calibre y trayecto normales. No identifico adenopatías mediastínicas. Esqueleto torácico sin lesiones de carácter agresivo. Cambios degenerativos en columna dorsal.
IMPRESIÓN: Leve enfisema pulmonar. Nódulo pulmonar derecho, de naturaleza indeterminada. Focos en vidrio esmerilado en lóbulo inferior derecho , que si bien impresionan de origen inflamatorio infeccioso, se sugiere controlar.